Informe de TC de tórax

Descripción de hallazgos:
Árbol tráqueo-bronquial principal permeable. Pulmones poco insuflados, sin imágenes de condensación. Pequeñas imagenes de impactación mucosa bronquial. Superficies pleurales y pericardio sin alteraciones. Corazón de tamaño normal. Grandes vasos mediastínicos de trayecto y calibre normales. No se observan linfonodos mediastínicos aumentados de tamaño. Esqueleto torácico dorsal con signos de espondilosis multifocal, no se observan lesiones destructivas.

Impresión diagnóstica:
Atelectasias subsegmentarias basales bilaterales.